Tomografía computada de tórax

Descripción de hallazgos:
Examen técnicamente adecuado, con opacificación apropiada de la arteria pulmonar y sus ramas. No se observan defectos de llenado en la circulación arterial pulmonar compatibles con trombos. Tronco de la arteria pulmonar de 29 mm de diámetro. Cámaras cardiacas de tamaño conservado, con relación VD/VI < 1. Aorta torácica con leve dilatación del segmento ascendente hasta 41 mm, sin cambios. Ateromatosis aórtica, de arterias coronarias y de troncos arteriales supraórticos. Vena cava superior de calibre normal. Catéteres venosos de inserción periférica y yugular derechos con extremo distal en vena cava superior. Árbol traqueo-bronquial principal permeable. Secreciones en la tráquea hasta la carina. Tubo traqueal a 50 mm de la carina. Retracción global de las areas de compromiso en vidrio esmerilado con signos sugerentes de organización. En el lóbulo inferior se observa mayor extensión de opacidades en vidrio esmerilado que lo comprometen en forma difusa. No se observa derrame pleural. Pericardio sin alteraciones. No se observan linfonodos mediastínicos aumentados de tamaño. Esqueleto torácico sin lesiones de aspecto agresivo.

Impresión diagnóstica:
Examen sin evidencias de tromboembolismo pulmonar. Hallazgos altamente sugerentes de neumonía por COVID-19, con signos de organización. Ateromatosis aortocoronaria y de vasos supraórticos.